INFORME DE TC DE TÓRAX
ANTECEDENTES: Hipertensión pulmonar severa. Obs tromboembolismo pulmonar.
DESCRIPCIÓN DE HALLAZGOS: En el territorio vascular pulmonar no se observan defectos de llene que sugieran trombos. El tronco de la arteria pulmonar aumentada de calibre, mide 39 mm. Aumento de calibre de arterias segmentarias. Corazón aumentado de tamaño con relación VD - VI menor de 1. Aorta torácica de trayecto y calibre conservado. Placas de ateroma en la pared aórtica. No se observan adenopatías hiliares o mediastínicas. Tráquea y bronquios permeables. No se observan focos de condensación ni nódulos sospechosos. Escasas imágenes de enfisema pulmonar Tenue patrón de atenuación en mosaico. No se observa derrame pleural. Linfonodos hiliares o mediastínicos de tamaño normal. Circulación bronquial no evaluable. Pequeña hernia diafragmática posterior con contenido adiposo. Bocio de predominio derecho.
IMPRESIÓN: Examen sin hallazgos sugerentes tromboembolismo pulmonar. Signos de hipertensión pulmonar. Leve enfisema pulmonar.